TOMOGRAFÍA COMPUTADA DE TÓRAX
HALLAZGOS: Vía aérea principal permeable. No se observa focos de condensación ni nódulos pulmonares mayores de 4 mm. No se observa derrame pleural. Grandes vasos mediastínicos permeables y de calibre normal. Corazón de tamaño normal. Linfonodos mediastínicos normales. Linfonodo hiliar derecho de 10 mm (imagen 75, serie 2). Pequeño nódulo hipodenso tiroideo izquierdo de 7 mm. Esqueleto torácico sin lesiones destructivas.
IMPRESIÓN DIAGNÓSTICA: Linfonodo hiliar derecho levemente aumentado de tamaño.